TC de tórax
Descripción de hallazgos: Examen técnicamente limitado por artefacto de movimiento. Tráquea y bronquios principales permeables, con secreciones en la tráquea y tubo traqueal a 10mm de la carina, el posición baja. Atelectasias subsegmentarias bibasales. No se observa imágenes de condensación ni nódulos. Superficies pleurales y pericardio sin alteraciones. Corazón de tamaño normal. Grandes vasos mediastínicos de trayecto y calibre normales. Placas ateromatosas calcificadas. No se observan linfonodos mediastínicos aumentados de tamaño. Fracturas costales bilaterales anteriores y posteriores.
Impresión: Atelectasias subsegmentarias bibasales. Tubo traqueal en posición baja. Fracturas costales bilaterales. Ateromatosis aórtica.